HALLAZGOS: Árbol traqueo-bronquial principal permeable. Enfisema pulmonar leve de distribución centrolobulillar y paraseptal, con predominio en lóbulos superiores. Nódulo de 5 mm en segmento lingular inferior (imagen 197), sin cambios. No se observa imágenes de condensación. No se observa las opacidades micronodulares en el LSD, LM y língula descritas en el examen previo Superficies pleurales, pericardio sin alteraciones. Corazón de tamaño normal. Placas cálcicas en vasos coronarios. No se observa linfonodos mediastínicos ni axilares aumentados de tamaño. Linfonodos hiliares bilaterales de hasta 10 mm, sin cambios respecto a estudios previos. Esqueleto torácico sin lesiones traumáticas ni infiltrativas evidentes.
IMPRESIÓN: Enfisema pulmonar, leve. Nódulo sólido en LSI, estable.